TOMOGRAFÍA COMPUTADA DE TÓRAX
HALLAZGOS: Tubo traqueal con su extremo distal a 18 mm. de la carina. El árbol tráqueo bronquial principal se encuentra permeable con secreciones que se proyectan hacia el bronquio fuente izquierdo. Moderado neumotórax bilateral Moderado derrame pleural derecho y atelectasias pasivas de lóbulo inferior. Leve derrame izquierdo y atelectasia completa del LII. Foco de condensación en el segmento apical y posterior del lóbulo superior derecho. Corazón de tamaño normal. Leve derrame pericárdico. Grandes vasos mediastínicos de trayecto conservado. El tronco de la arteria pulmonar mide 32 mm. y la raíz de la aorta mide 38 mm. No se identifica linfonodos mayores a 10 mm. Catéteres venosos centrales yugular derecho y yugular izquierdo, ambos con su extremo distal a nivel de la vena cava superior. Rasgo de fractura oblicuo en el arco anterior de la tercera, cuarta y quinta costilla izquierda, y cuarta y quinta derecha.
IMPRESIÓN DIAGNÓSTICA: Moderado neumotórax bilateral. Derrame pleural derecho moderado e izquierdo leve. Atelectasia de lóbulos inferiores. Foco de condensación en segmento apical y posterior del lóbulo superior derecho. Fracturas costales bilaterales. Tubo traqueal cercano a la carina.